Antecedentes clínicos:
Control poliadenopatías, leucemia, post bolos de Metilprednisolona. Se compara con examen de febrero de 2017.

Descripción de hallazgos:
Vía aérea central permeable. Tapones mucosos en bronquios segmentarios y subsegmentarios de lóbulos inferiores y LM. Engrosamiento bronquial difuso. No se observa focos de condensación. Se han resuelto las opacidades en vidrio esmerilado y los pequeños focos de relleno alveolar descritos en el examen previo. Bandas atelectásicas bibasales en lóbulo medio. No se observa derrame pleural. Grandes vasos mediastínicos mediales y de calibre conservado. Calcificaciones parietales aórticas. Corazón de tamaño conservado, sin derrame pericárdico. Calcificaciones en el plano valvular aórtico. Persiste extenso compromiso adenopático cervical inferior, axilar, mediastínico e hiliar, con algunos ganglios de leve mayor tamaño que en examen previo y el resto permanece relativamente estable. Esqueleto sin lesiones infiltrativas. Clip metálico en las partes blandas de la pared torácica lateral derecha.

Impresión diagnóstica:
Resolución del vidrio esmerilado pulmonar bilateral. Adenopatías multicompartimentales, concordantes con el diagnóstico de referencia.